Informe de TC de tórax
Hallazgos: Tejido adiposo subcutáneo adelgazado. Árbol tráqueo-bronquial principal permeable. Lóbulos superiores muy disminuidos de volumen con agrupamiento de bronquios dilatados , asociado a focos de condensación distales con calcificaciones, sugerentes de proceso crónico. Múltiples nódulos, asociado a imagen de “árbol en brote”, de predominio periférico y lóbulos inferiores y lóbulo medio. Los nódulos decritos son compatibles con impactación mucosa o bronquiolitis infecciosa. Bronquiectasias en el lóbulo medio. No se observa derrame pleural Grandes vasos mediastínicos de trayecto y calibre normal. Corazón de tamaño normal. Aorta con calcificaciones parietales
Impresión diagnóstica: - Atelectasia cicatricial de los lobulos superiores. - Signos sugerentes de proceso infeccioso centrado en la via aérea periferica, de predominio basal y lóbulo medio. Dentro de los diagnósticos considerer infección por mycobacterium.